TC de tórax
Descripción de hallazgos: Catéter venoso central yugular derecho con su extremo en aurícula derecha. Arbol traqueo-bronquial principal permeable. Tubo endotraqueal con su extremo a 52 mm de la carina. Condensación asociada a atelectasia de ambos lóbulos inferiores y del lóbulo medio, mas acentuado en comparación con estudio previo. Pequeño foco de condensación en el segmento anterior del LSD. Leve derrame pleural a derecha. Grandes vasos medistínicos de trayecto y calibre normales. Corazón de tamaño nornal. Pericardio sin alteraciones. Linfonodos mediastínicos de tamaño normal. Resto del examen sin cambios.
Impresión: Focos bilaterales de condensación asociada a atelectasia que compromete ambos lóbulos inferiores y el lóbulo medio, de mayor cuantía que en examen previo. Ha aparecido un pequeño foco en el segmento anterior del LSD.